INFORME DE TC DE TÓRAX
HALLAZGOS: Vía aérea principal permeable. No se observa focos de condensación ni nódulos pulmonares. Leve enfisema pulmonar paraseptal. No se identifica derrame pleural. Grandes vasos mediastínicos permeables y de calibre normal. Corazón de tamaño normal, no se observa derrame pericárdico. No se identifican adenopatías ni lesiones óseas de aspecto agresivo. Reservorio en pared torácica derecha, con extremo de catéter en vena cava superior.
IMPRESIÓN DIAGNÓSTICA: Sin evidencias de diseminación torácica. Leve enfisema pulmonar.